Tomografía computada de tórax
Hallazgos: Árbol traqueo-bronquial principal permeable. Engrosamiento reticular de distribución periférica bilateral asociado a bronquiectasias y bronquiolectasias por tracción, homogéneo, con gradiente ápico-basal, pero con compromiso de las regiones anterolaterales de los lóbulos superiores, algunos pequeños focos de condensación asociados y con disminución de volumen de los lóbulos inferiores, lóbulo medio y língula. No se identifica panal. La extensión del compromiso visualmente estimada en más de un 20% del parénquima pulmonar y ha aumentado respecto a 2018. No se observan focos de condensación ni nódulos. Superficies pleurales y pericardio sin alteraciones. Corazón de tamaño normal. Tronco de la arteria pulmonar de calibre normal, mide 20 mm de diámetro transverso. Aorta de calibre normal. No se observan linfonodos mediastínicos aumentados de tamaño. Linfonodo axilar derecho de 9 mm, redondeado, inespecífico. Esqueleto torácico sin lesiones. Nódulo hipodenso tiroideo izquierdo de 10 mm. Esófago dilatado. Colecistolitiasis.
Impresión: Enfermedad pulmonar difusa con fibrosis, con patrón compatible con neumonía intersticial no específica (NSIP) fibrosa y pequeñas condensaciones, que pueden reflejar áreas de neumonía organizada asociada, mayor que en 2018. Dilatación esofágica. Nódulo tiroideo izquierdo. Colecistolitiasis.